Tomografía computada de tórax

Descripción de hallazgos:
Arbol traqueobronquial principal permeable. Pequeños nódulos pulmonares sólidos de menos de 3 mm, inespecíficos. No se observa imágenes de condensación. Bandas atelectásicas en el segmento lingular inferior. Pleura y pericardio de aspecto normal. Vasos mediastínicos de calibre normal, la aorta ascendente mide 35 mm y el tronco de la arteria pulmonar 24 mm. Corazón de tamaño normal. No se observa linfonodos mediastínicos mayores de 10 mm. Algunos linfonodos calcificados, el mayor de ellos prevascular anterior a la vena cava superior de 10 mm. Esófago con contenido líquido en su interior, a nivel infracarinal se observa una saliente de perfil sacular de 35 x 18 mm, sin aumento de atenuación del tejido adiposo adyacente. Defecto parietal diafragmático bilateral, con contenido adiposo intratorácico, compatible con hernias. Deformidad del arco posterior de la 10° costilla derecha, del segmento lateral de la 9° costilla derecha, sugerentes de fracturas costales antiguas consolidadas.

Impresión:
Diminutos nódulos pulmonares de aspecto inespecífico. Divertículo esofágico, sin signos de complicación.